INFORME DE TC DE TÓRAX
DESCRIPCIÓN DE HALLAZGOS: Artefacto por movimiento respiratorio, mayor en las bases, que disminuye la calidad de imagen. Vía aérea principal permeable. Opacidades en vidrio esmerilado y de relleno alveolar periféricas en el lóbulo superior izquierdo, algunas de morfología nodular, otra en segmento posterior del lóbulo superior derecho y en los lóbulos inferiores. No se observa derrame pleural. Grandes vasos mediastínicos de calibre normal. Corazón tamaño normal, no se observa derrame pericárdico. Catéter central periférico derecho con extremo distal en la unión cavo atrial superior. No se observaron adenopatías mediastínicas. Linfonodos axilares y supraclaviculares de hasta 13 mm. Sin lesiones óseas de carácter agresivo.
IMPRESIÓN: Hallazgos imagenológicos altamente sugerentes de neumonía Covid 19. Adenopatías axilares y supraclaviculares.